TC de tórax
Hallazgos: Tráquea y bronquios principales permeables, pulmones regularmente insuflados, con opacidad hipo ventilatoria basal bilateral la que se revierte en posición prono. En el segmento posterior del lóbulo superior derecho se observa un nódulo parcialmente calcificado de 4 mm. No se observa adenopatía. Corazón y vasos mediastínicos de calibre y trayecto normales.
Impresión: Pequeño nódulo pulmonar del lóbulo superior derecho, de aspecto benigno.